Tomografía computada de tórax

Antecedentes:
Esclerodactilia.

Hallazgos:
Tráquea y bronquios permeables. Bronquiectasias cilíndricas de predominio en ambas bases pulmonares, sin cambios inflamatorios asociados. Banda atelectásica subsegmentaria en el lóbulo inferior derecho. No se observan focos de condensación ni nódulos sospechosos. Tenue patrón de atenuación en mosaico basal, con mayor probabilidad por cambios obstructivos de la vía aérea distal. Superficies pleurales normales. Grandes vasos del mediastino de trayecto y calibre conservado. Corazón de tamaño normal. No se observan linfonodos mediastínicos aumentados de tamaño. Ganglio paracardíaco, subdiafragmático aumentado de tamaño, mide 8 mm en el eje menor. Cambios degenerativos de columna dorsal.

Impresión diagnóstica:
Bronquiectasias cilíndricas bilaterales. Adenopatía paracardíaca aislada.